Hallazgos: Examen limitado por artefacto de movimiento respiratorio. Buena opacificación de la arteria pulmonar y sus ramas. No se observa defectos de llene en el árbol arterial pulmonar sugerente de trombos. Tronco de la arteria pulmonar de 27 mm de diámetro. Cámaras cardíacas de tamaño conservado, con relación VD/VI menor a 1. Restantes vasos del mediastino de calibre normal. Ateromatosis aórtica calcificada. Atelectasia y condensación de los lóbulos medio e inferior derecho y de la región central del lóbulo superior derecho, observándose una lesión hipodensa mal delimitada de la región central en el segmento basal posterior del lóbulo inferior e infiltración de las estructuras bronquiales del pulmón derecho hasta nivel de la carina, con disminución de calibre del bronquio del lóbulo superior y amputación de los bronquios de los lóbulos medio e inferior. No se identifica la vena pulmonar inferior derecha. En el parénquima del lóbulo inferior derecho presenta densidad heterogénea en la periferia. Nódulos pulmonares bilaterales de distribución aleatoria de hasta 6 mm. Engrosamiento septal liso del parénquima pulmonar visible derecho. Adenopatías cervicales inferiores, paratraqueales superiores e inferiores bilaterales, prevasculares, subaórticas, subcarinales e hiliares derechas, de hasta 16 mm. También hay adenopatías retrocrural de 21 mm y retroperitoneales de 14 mm. Linfonodos hiliares izquierdos de hasta 7 mm. Moderado derrame pleural derecho y laminar a izquierda, con realce de las hojas pleurales a derecha. Nódulo tiroideo izquierdo hipodenso y parcialmente calcificado de 19 mm. Múltiples lesiones osteolíticas vertebrales, costales bilaterales y escapulares bilaterales de hasta 26 mm, con componente de partes blandas. La lesión del cuerpo vertebral de T10 determina compresión del canal raquídeo. Nódulo sólido suprarrenal izquierdo de 25 mm.
Impresión diagnóstica: Sin evidencias de tromboembolismo pulmonar. Compromiso pulmonar derecho de aspecto neoplásico según lo descrito, asociado a adenopatías cervicales inferiores, mediastínicas y retroperitoneales e implantes secundarios pulmonares bilaterales, suprarrenal izquierdo y óseos, con compresión del canal raquídeo a nivel dorsal inferior. Derrame pleural bilateral, a derecha posiblemente exudado. Adenopatías hiliares izquierdas. Nódulo tiroideo izquierdo. Ateromatosis aórtica.